Informe de TC de tórax

Descripción de hallazgos:
Árbol tráqueo-bronquial principal permeable. Pulmones sin imágenes de condensación. Nódulo en vidrio esmerilado de 5 mm en el segmento posterior de lóbulo inferior izquierdo (imagen 98) y 2 nódulos sólidos bien definidos de 4 mm y 3 mm en segmentos lateral de lóbulo inferior derecho (imagen 104) y apicoposterior del lóbulo superior izquierdo (imagen 156), respectivamente. No se observa derrame pleural. Grandes vasos mediastínicos de trayecto y calibre normal. No se observa adenopatías mediastínicas No se visualizan lesiones óseas traumáticas ni destructivas en pared torácica

Impresión:
Nódulos pulmonares bilaterales de naturaleza indeterminada. Si existieran factores de riesgo requeririan control en un año.